DESCRIPCIÓN DE HALLAZGOS: Tráquea y bronquios permeables. Secreciones bronquiales derechas. En el parénquima se observan numerosos nódulos pulmonares de distintos tamaños, distribuidos al azar, de hasta 2.2 cm. de diámetro, compatible con metástasis. Leve derrame pleural derecho, con densidad en rango líquido sin evidente engrosamiento pleural. Ascenso del hemidiafragma derecho. Grandes vasos mediastínicos de trayecto y calibre conservado. Defecto de llene en arteria para el lóbulo medio a la altura de su bifurcación y en arteria para el lóbulo inferior izquierdo que se extiende al segmento basal posterior por un corto trayecto. Corazón de tamaño normal. Derrame pericárdico leve. Linfonodo mediastínico paratraqueal izquierdo retrocrural y paracardíaca aumentados de tamaño, de hasta 13 mm., Engrosamiento peribronquial hiliar bilateral. En la estructura ósea no se observan lesiones destructivas.
IMPRESIÓN DIAGNÓSTICA: Tromboembolismo pulmonar sin signos de sobrecarga ventricular derecha. Metástasis pulmonares. Derrame pleural derecho leve. Derrame pericárdico leve. Adenopatías mediastínicas.